Tomografía computada de tórax
Descripción de hallazgos: Tráquea y bronquios de calibre normal, permeables. Escasas secreciones traqueales. Bandas atelectásicas subsegmentarias en el lóbulo inferior derecho y algunas bronquioloectasias cilíndricas adyacentes, posiblemente residuales. No se identifican imágenes de condensación ni nódulos pulmonares mayores de 3 mm. Superficies pleurales y pericardio sin alteraciones. Grandes vasos mediastínicos de trayecto y calibre normales. Pequeña placa calcificada en origen de la arteria subclavia izquierda. Corazón de tamaño normal. No se identifican linfonodos mediastínicos y ni axilares mayores de 10mm. Esqueleto torácico sin lesiones de aspecto destructivo ni infiltrativo evidentes.
Impresión diagnóstica: Mínima ateromatosis de vasos supraaórticos.